INFORME DE TC DE TÓRAX

HALLAZGOS:
Árbol traqueo-bronquial principal permeable. Disminución de volumen de los segmentos apical y posterior del lóbulo superior derecho, con presencia de bandas parenquimatosas retractiles, algunas bronquiectasias y calcificaciones endobronquiales y del parénquima. Otras pequeñas calcificaciones endobronquiales en el segmento superior del lóbulo inferior derecho. No se observa imágenes de condensación. Nódulo sólido de 6 mm de bordes bien definidos, subpleural en el segmento lateral del lóbulo medio (imagen 140). Nódulo sólido de 2 mm en el segmento apicoposterior del lóbulo superior izquierdo (imagen 89) No se observa derrame pleural ni pericárdico. Corazón de tamaño normal. Grandes vasos mediastínicos de trayecto y calibre normales. No se observa adenopatías hiliares ni mediastínicas. Linfonodos hiliares derechos calcificados. Esqueleto torácico sin lesiones traumáticas ni infiltrativas evidentes. Disminución difusa de la densidad hepática, compatible con esteatosis.

IMPRESIÓN:
Cambios de aspecto secuelar tuberculoso en el lóbulo superior derecho. Pequeños nódulos pulmonares, inespecíficos.